TC de tórax
Antecedentes: Glomerulonefritis rápidamente progresiva. MPO positivo. Obs compromiso pulmonar.
Descripción de hallazgos: Vía aérea permeable, de grosor y calibre conservado. Opacidades nodulares con atenuación en vidrio esmerilado y algunas de leve relleno alveolar más numerosas en las regiones superiores que miden entre 5 y 16 mm. No se observan nódulos sólidos. Placa pleural derecha calcificada. Aorta de trayecto y calibre conservado. Arteria pulmonar de calibre normal. Corazón normal. Linfonodos hiliares y mediastínicos de tamaño normal, algunos hiliares derechos calcificados. Esófago de grosor conservado. Estructura ósea sin lesiones destructivas o infiltrativas.
Impresión diagnóstica: Focos nodulares con atenuación en vidrio esmerilado y algunos con relleno alveolar, que son concordantes con el antecedente de vasculitis.